Descripción de hallazgos:
Tráquea, bronquios fuentes y ramas derechas permeables. Masa heterogénea central de límites imprecisos en el lóbulo superior izquierdo que amputa el bronquio lobar superior y provoca atelectasia lobar. Engloba las estructuras vasculares del hilio, sin amputarlas. Moderado enfisema paraseptal y centrolobulillar confluente, con compromiso predominante de lobulos superiores. Corazón de tamaño normal. Grandes vasos mediastínicos de trayecto y calibre normales. Ateromatosis calcificada aortica. En los segmentos visibles de la aorta abdominal se visualiza parcialmente un aneurisma, Adenopatías hiliares bilaterales, subcarinales, paraorticas, paratraqueales superiores izquierdas. Esqueleto torácico sin lesiones traumáticas ni infiltrativas evidentes.

Impresión:
Compatible con neoplasia central del LSI, que determina atelectasia lobar. Adenopatías hiliares bilaterales, subcarinales, paraórticas y paratraqueales izquierdas. Moderado enfisema pulmonar paraseptal y centrolobulillar.